Tomografía computada de tórax
Hallazgos: Árbol tráqueo-bronquial principal permeable. Imágenes de impactación mucosa de la vía aérea distal en lóbulos superiores (p.ej. a derecha imágenes 63, 71 y 87 e imágenes 69 y 81 a izquierda). Adecuada insuflación pulmonar. Pequeño foco de condensación en la periferia del segmento lateral del lóbulo medio y otro foco en vidrio esmerilado en segmento basal posterior del lóbulo inferior izquierdo. Nódulos subsólidos menores de 5 mm en segmento apicoposterior del lóbulo superior izquierdo (p.ej. imágenes 67 y 75) y otro de 5 mm pericisural (imagen 106). Aorta torácica levemente dilatada en segmento ascendente donde alcanza los 41 mm de diámetro. Calcificaciones parietales en aorta ascendente, en el arco y aorta descendente. Placas de ateroma cálcico en el origen de arterias subclavias. No se observa derrame pleural ni pericárdico. Corazón de tamaño normal. Calcificaciones coronarias. No se observa linfonodos mediastínicos aumentados de tamaño. Cambios degenerativos en esqueleto torácico, con esclerosis e irregularidad de las plataformas de algunos cuerpos vertebrales. Aumento difuso del tamaño de la glándula tiroides.
Impresión: Peueño foco de condensación y otro en vidrio esmerilado de aspecto inflamatorio infeccioso, en lóbulo medio y lóbulo inferior izquierdo respectivamente. Nódulos subsólidos, inespecíficos. Dado antecedentes también pueden ser de origen inflamatorio. Ateromatosis cálcica aortica, coronaria y de vasos supraaórticos. Leve dilatación de la aorta ascendente. Bocio.